TC de tórax
Hallazgos: Árbol traqueo-bronquial principal permeable. Engrosamiento bronquial difuso. No se observa focos de condensación. Nódulo sólido de 8 mm en segmento apical del lóbulo superior derecho (imagen 54), sin cambios respecto a estudio de 2016. No se observan nódulos sospechosos. Bronquiectasias cilíndricas y quísticas asociadas a atelectasia cicatricial en el segmento ápico-posterior de lóbulo superior izquierdo, similar a estudio previo. Retículo fino periférico bibasal asociado a tenues áreas de opacidad en vidrio esmerilado. Bronquiectasias cilíndricas en ambos bases pulmonares. No se observa panal. Pericardio fino, sin derrame. No se observa derrame pleural. Tronco arteria pulmonar levemente dilatado, mide 32 mm, con relación arteria pulmonar/ Aorta menor de 1. Restantes grandes vasos mediastínicos de calibre conservado. Placas ateromatosas calcificadas en aorta y tronco vasculares supraaórticos. Corazón aumentado de tamaño. Calcificaciones en vasos coronarios. Marcapaso en región torácica izquierda con electrodos con extremos distales en aurícula y ventrículo derechos. Linfonodos mediastínicos menores de 10 mm. Esqueleto torácico sin lesiones de aspecto destructivo evidentes. Cambio degenerativos en columna dorsal y calcificación de cartílagos costales. Imagen de aspecto quístico renal derecho de 54 mm.
Impresión diagnóstica: Leve retículo y vidrio esmerilado en bases, que pueden corresponder a un hallazgo esperable para la edad o eventualmente a compromiso intersticial incipiente, que no ha variado significativamente. Atelectasia cicatricial apical izquierda, asociado a bronquiectasias, sin cambios. Bronquiectasias cilíndricas basales bilaterales. Nódulo pulmonar derecho estable al comparar con estudio del 2016, lo que sugiere benignidad. Cardiomegalia. Ateromatosis aórtica y de vasos supraaórticos. Leve dilatación del tronco la arteria pulmonar.